Descripción de hallazgos:
Examen técnicamente adecuado, con buena opacificación de la arteria pulmonar y sus ramas. No se observan defectos de llene en el árbol arterial pulmonar compatibles con trombos. Tronco de la arteria pulmonar de 26 mm de diámetro, normal. Cámaras cardiacas de tamaño conservado, con relación VD/VI < 1. Grandes vasos mediastínicos de calibre normal, permeables. Placas parietales calcificadas y otras blandas, algunas de ellas con signos de ulceración en aorta y arteria subclavia izquierda. No se observa adenopatías mediastínicas. No se aprecia derrame pleural. Árbol traqueo-bronquial principal permeable. Atelectasias subsegmentarias basales izquierdas. No se observa imágenes de condensación ni nódulos sospechosos. Quiste simple de 8 mm en el LSD. Esqueleto torácico sin lesiones traumáticas ni infiltrativas evidentes. Imagen de aspecto no agresivo en cuerpos vertebrales de T2 y T10, sugerentes de hemangiomas.

Impresión:
Examen sin evidencias de tromboembolismo pulmonar. Atelectasias subsegmentarias basales izquierdas. Ateromatosis aortica y de vasos supra-aorticos.